Informe de TC de tórax
Hallazgos: Traquea y bronquios permeables, de calibre normal. No se observan focos de condensación ni nódulos mayores de 3 mm. Quiste del espacio aéreo aislado en el lóbulo inferior derecho. Escasas opacidades vidrio esmerilado la base izquierda, inespecíficas que estaba presentes previamente. Superficies pleurales normales, sin derrame. Aorta torácica y arteria pulmonar de calibre conservado. Corazón de tamaño normal. No se observan adenopatías hiliares o mediastínicas. No se identifican lesiones óseas.
Impresión: Examen sin hallazgos sugerentes de diseminación en el tórax.